Hallazgos: Tráquea y bronquios fuentes de trayecto y calibre conservado, permeables. Adenopatías en ambas cadenas mamarias internas, las mayores a derecha de hasta 15 mm de diámetro, Adenopatía mediastínica paratraqueal inferior izquierda de 11 mm en el eje menor, . Adenopatía mediastínica prevascular de 10 mm, . Adenopatías paracardíacas derechas, de 13 mm de diámetro En el hemitórax derecho se observa numerosos engrosamientos nodulares pleurales (o subpleurales). La de mayor tamaño se ubica en la superficie diafragmática en base pulmonar derecha que mide 4 cm y que impronta la superficie del hígado, probablemente infiltrándolo. También se observa varios nódulos pleurales en el plano de la cisura mayor a derecha. En el segmento lateral del lobulo medio se observa una condensación periférica asociada a engrosamiento pleural y nódulos extrapleurales. Escaso enfisema pulmonar. Nodulo de 6 mm de diámetro en el segmento superior del lobulo inferior derecho, sin variaciones.
Impresión diagnóstica: Lesión periférica del lóbulo medio cuya naturaleza no es posible precisar,